TOMOGRAFÍA COMPUTADA DE TÓRAX

HALLAZGOS:
Examen técnicamente adecuado, con buena opacificación de la arteria pulmonar y sus ramas. No se observan defectos de llene categóricos en el árbol arterial pulmonar que sugieran trombos. Tronco de la arteria pulmonar de 20 mm de diámetro. Cámaras cardiacas con relación VD/VI < 1. Imagen aneurismática sacular parcialmente trombosada en el aspecto lateral derecho de la aorta descendente a nivel de T10, de 47 mm de diámetro mayor, sin signos de sangrado activo arterial, sin embargo de pared parcialmentre delimitada y con leve condensación adyacente. Aorta elongada con presencia de múltiples placas ateromatosas. No se observa dilatación patológica de las arterias bronquiales. No se observa dilatación de arterias bronquiales. No se observan linfonodos mediastínicos mayores de 10 mm. Superficies pleurales y pericardio sin alteraciones. Tráquea y bronquios principales permeables. Imágenes de relleno alveolar centrolobulillar en el hemitórax derecho, que se distribuyen mayoritariamente en el lóbulo inferior y medio observando también presencia de ellas en los segmentos posterior y anterior del LSD. En el pulmón izquierdo hay escasas opacidades en vidrio esmerilado. Nódulo pulmonar en el lóbulo inferior izquierdo contactando la superficie pleural de 13 mm de diámetro, gruesas calcificaciones en su espesor. Bandas atelectasias subsegmentarias bibasales. Espondilosis dorsal con aumento de la cifosis dorsal.

IMPRESIÓN:
Múltiples imágenes de relleno alveolar de predominio derecho con aspecto de hemorragia alveolar. Aneurisma aórtico sacular de la aorta descendente, parcialmente trombosado, sin signos de sangrado activo actual. No podemos descartar una rotura contenida de este aneurisma y que este sea el responsable de la hemorragia alveolar. Nódulo pulmonar izquierdo de aspecto no agresivo. Extensa ateromatosis aortica.